Hallazgos:
Árbol traqueo bronquial principal permeable. Enfermedad intersticial pulmonar con signos de fibrosis sin cambios significativos respecto a estudio anterior. No se identifica derrame pleural. Discreto aumento de tamaño de nódulos pulmonares descritos en estudio anterior, a modo de ejemplo, un nodulo en el segmento apico posterior izquierdo que antes media 4,2mm actualmente mide 7,3mm. Ha aparecido un nódulo solido de 6 mm en segmento lingular inferior. Grandes vasos mediastínicos de trayecto y calibre normales. El tronco de la arteria pulmonar mide 29mm. Placas aorticas calcificadas. Linfonodos mediastínicos sin câmbios significativos. Corazón de tamaño normal. Nódulo tiroideo derecho, sin cambios.

Impresión:
Enfermedad pulmonar intersticial difusa con signos de fibrosis, sin cambios significativos. Aumento de tamaño y numero de nódulos izquierdos. Se sugiere controlar. Nódulo tiroideo derecho.